HALLAZGOS: Árbol traqueo-bronquial principal permeable, con cánula de traqueostomía a 57 mm de la carina. Engrosamiento parietal concéntrico de la tráquea, inespecífico. No se observa imágenes de condensación ni nódulos sospechosos. Nódulos calcificados en lóbulo superior derecho, benignos, sin cambios. Leve enfisema paraseptal y centrolobulillar. Bandas atelectásicas bibasales. Escasos cambios de aspecto post actínico en las regiones mediales de los lóbulos superiores. No se observa derrame pleural ni pericárdico. Corazón de tamaño normal. Placas calcificadas coronarias. Grandes vasos mediastínicos de trayecto y calibre normales. Ateromatosis aortica leve. No se observa adenopatías mediastínicas. Esclerosis del tercer arco costal anterior izquierdo, sin cambios. Cambios de aspecto postquirúrgico cervicales inferiores.
IMPRESIÓN: Examen sin evidencia de diseminación torácica. Leve enfisema pulmonar. Ateromatosis aorto-coronaria.